Informe de TC de tórax
Descripción de hallazgos: Examen técnicamente adecuado, con buena opacificación de la arteria pulmonar y sus ramas. No se observan defectos de llene en el árbol arterial pulmonar compatibles con trombos. Tronco de la arteria pulmonar de 27 mm de diámetro. Relación VD/VI < 1. Ambos valores en rango normal. Grandes vasos mediastínicos sin alteraciones. No se observan linfonodos mediastínicos aumentados de tamaño. Corazón de tamaño normal. Árbol traqueo-bronquial principal permeable. Multiples opacidades difusas en vidrio esmerilado, de predomino apical y bi basales con distribución centrolobulillar asociado a discreto engrosamiento septal e interlobulillar con bandas atelectásicas y focos de condensación bi basales. Linfonodos hiliares y de ventana aortopulmonar aumentados de tamaño. Pequeño nódulo calcificado de 3 mm en segmento superior del LII.
Impresión: Examen sin evidencias de tromboembolismo pulmonar. Opacidades difusas en vidrio esmerilado y condensación bibasal que impresiona estar en el contexto de neumonia atípica ¿Pneumocistis Jiroveci?